Tomografía computada de tórax

Hallazgos:
Artefacto de movimiento respiratorio que deteriora la calidad de la imagen, en estas condiciones se observa: Tubo endotraqueal con extremo distal a 57 mm de la carina. Grandes vasos mediastínicos de trayecto y calibre normal. Tronco de la arteria pulmonar mide 26 mm. Mínimas placas ateromatosas cálcicas en la aorta. Engrosamiento bronquial bilateral. Algunas imágenes de vidrio esmerilado, algunos quistes pulmonares bilaterales, probablemente reflejando mínimo enfisema. Atelectasia con bronquios permeables del lóbulo inferior derecho. Pequeños focos de condensación en el segmento superior del lóbulo inferior izquierdo No se observa nódulos pulmonares de aspecto sospechoso. Escaso derrame pleural bilateral. No se observa linfonodos mediastínicos aumentados de tamaño. Corazón de tamaño normal. Sin derrame pericardico. Calcificación aórtica y coronaria. Esqueleto torácico sin lesiones infiltrativas ni traumáticas. Sonda enteral avanzada hasta estomago.

Impresión:
Atelectasia del lóbulo inferior derecho , pequeños focos de condensación en el lóbulo inferior izquierdo. Escaso derrame pleural bilateral. Ateromatosis cálcica aortocoronaria.